TC DE TÓRAX
ANTECEDENTES: Contusión pulmonar. Se cuenta con Angio TC de hace tres días para comparar (13 de diciembre de 2019).
DESCRIPCIÓN DE HALLAZGOS: Vía aérea permeable. Disminución de tamaño y densidad del pequeño foco de relleno alveolar en el segmento basal medial derecho. Las opacidades en vidrio esmerilado y focos de relleno alveolar posteriores en ambos lóbulos inferiores así como el aumento de atenuación en vidrio esmerilado del segmento superior del lóbulo inferior izquierdo, también han disminuido. Ha aparecido leve derrame pleural derecho y laminar a izquierda, con densidad líquida. Se ha resuelto el mínimo neumotórax bilateral. Aorta de trayecto y calibre conservado. Arteria pulmonar de calibre normal. Corazón de tamaño normal. No se observan colecciones mediastínicas ni signos de neumomediastino. Estructura ósea torácica sin cambios.
IMPRESIÓN DIAGNÓSTICA: Focos de contusión pulmonar en los lóbulos inferiores, que han disminuido de densidad y tamaño. Se ha resuelto el neumotórax y neumomediastino. Se ha agregado leve derrame pleural bilateral. Resto del estudio sin nuevos hallazgos.